Informe de TC de tórax
Hallazgos: Se ha instalado reservorio de quimioterapia sobre músculo pectoral derecho, con extremo distal en aurícula derecha. Tráquea y bronquios principales permeables, de calibre normal. Persisten los nódulos pulmonares bilaterales descritos previamente, sin cambios de morfología ni tamaño. En el mayor de ellos ubica en el segmento basal lateral izquierdo y mide 6 mm (imagen 216). No han aparecido otros nódulos. No se observa condensación ni derrame pleural. Grandes vasos mediastínicos de trayecto y calibre normal. No se observan linfonodos mediastínicos mayores a 10 mm. Corazón de tamaño normal. Lesiones de cuerpos vertebrales sin cambios respecto a estudio previo.
Impresión: Nódulos pulmonares sin cambios significativos.